Tomografía computada de tórax
Hallazgos: Tráquea y bronquios principales permeables de calibre normal. Parénquima pulmonar de estructura normal, sin focos de condensación ni nódulos sospechosos. No se observa derrame pleural. Grandes vasos de trayecto y calibre normal. El tronco de la arteria pulmonar mide 26 mm. Corazón de tamaño normal. Pericardio sin alteraciones. Linfonodos mediastínicos, hiliares y parietales normales.
Impresión diagnóstica: Control de cáncer testicular operado sin hallazgos de significado patológico.